TC DE TÓRAX

DESCRIPCIÓN DE HALLAZGOS:
Tráquea y bronquios principales permeables. Disminución del derrame pleural izquierdo, actualmente laminar. Disminución de los focos de vidrio esmerilado bilaterales. Bandas pleuroparenquimatosas bibasales sin cambios.. Grandes vasos mediastínicos permeables. Dilatación de la aorta ascendente hasta 39 mm, sin cambios. Ateromatosis aórtica. No se identifican linfonodos mediastínicos, hiliares ni axilares aumentado de tamaño. Catéter epicutáneo derecho con extremo distal en unión cavo atrial. Sonda de alimentación con extremo distal en yeyuno.

IMPRESIÓN:
Disminución del derrame pleural izquierdo y de los focos de vidrio esmerilado bilaterales. Resto sin cambios.